Hallazgos: Tráquea y bronquios principales permeables, algunas Secreciones adosadas a la pared en tráquea y bronquios segmentarios. Focos de condensación y atelectasia en ambos lóbulos inferiores. Focos de relleno alveolar en segmento ápico posterior , língula de lóbulo superior izquierdo y segmento anterior de lóbulo superior derecho. Pequeños focos nodulares en vidrio esmerilado en segmento posterior del lóbulo superior derecho, uno de 8 mm (imagen 147) y otro de 5 mm (imagen 137). Derrame pleural moderado bilateral, algo mayor a izquierda. Grandes vasos mediastínicos de calibre normal. Leve ateromatosis aórtica. Corazón de tamaño normal. No observo derrame pericárdico. No observo linfonodos aumentados de tamaño. No se identifican lesiones óseas de aspecto agresivo.
Impresión diagnóstica: Focos de relleno alveolar pulmonar bilaterales, sugerentes de proceso inflamatorio - infeccioso. Atelectasias en lóbulos inferiores , en el contexto de derrame pleural moderado bilateral.